TC de tórax
Hallazgos: Árbol traqueo-bronquial principal permeable. No se observan imágenes de condensación ni nódulos sospechosos. Extenso retículo periférico bilateral, sin un claro gradiente ápico-basal, con panal y bronquiolectasias por traccion y tenues opacidades en vidrio esmerilado bibasales. No se observa derrame pleural. Corazón de tamaño normal. Pequeña calcificación en el plano valvular aórtico. Mínimo derrame pericárdico, alcanzando un espesor de 5 mm. Leve dilatación del tronco de la arteria pulmonar, mide 32 mm a nivel de la bifurcación (la aorta ascendente mide 30 mm). Restantes grandes vasos mediastínicos de trayecto y calibre normales. Algunas placas calcificadas aórticas. Adenopatías paratraqueales inferiores derechas, subcarinal, paraaórticas y subaórtica de hasta 17 mm. Esqueleto torácico sin lesiones de aspecto agresivo.
Impresión diagnóstica: Signos de enfermedad intersticial difusa fibrosante, con patrón UIP. Mínimo derrame pericárdico. Leve dilatación de la arteria pulmonar, probablemente por hipertensión pulmonar. Ateromatosis aórtica. Adenopatáis mediastínicas, inespecíficas.